TC DE TÓRAX

DESCRIPCIÓN DE HALLAZGOS:
Tráquea y bronquios principales permeables. Algunas secreciones en el lumen de la tráquea. Grandes vasos mediastínicos de calibre y trayecto normales. Leve aumento de tamaño de algunos nódulos pulmonares, a modo de ejemplo, un nódulo del segmento basal posterior del lóbulo inferior derecho mide 5 mm y medía 3 mm (imagen 254), uno subpleural del segmento apicoposterior de lóbulo superior izquierdo aumentó de 4 a 6 mm y otro del segmento basal anteromedial del lóbulo inferior izquierdo que mide 9 mm medía 7 mm. Los restantes nódulos no han aumentado significativamente de tamaño. Estabilidad de las lesiones cicatriciales apicales. No se observa imágenes de condensación, derrame pleural ni neumotórax. Corazón de tamaño normal. No hay derrame pericárdico. Linfonodos paracardíacos derechos y en cadenas mamarias internas de hasta 5 mm. Esqueleto torácico sin lesiones traumáticas ni infiltrativas evidentes Reservorio de quimioterapia posicionado en la región pectoral izquierda, con catéter con extremo distal en la vena cava superior. Glándula tiroides heterogénea.

IMPRESIÓN:
Leve aumento de tamaño de algunos nódulos pulmonares. Pequeñas adenopatías paracardíacas y en cadenas mamarias.